Informe de TC de tórax

Antecedentes clínicos:
Trauma esplénico estable, politraumatismo de alta energía.

Hallazgos:
Vía aérea principal permeable. No se observa focos de condensación. Atelectasias bibasales, mayores a izquierda. No se identifica nódulos pulmonares sospechosos. Derrame pleural laminar bilateral. Grandes vasos mediastínicos permeables y de calibre normal. No se observan signos de sangrado activo en el tórax. Corazón de tamaño normal, sin derrame pericárdico. No se observa colecciones mediastínicas ni neumotórax. Linfonodos mediastínicos de tamaño normal. Pequeña fractura no desplazada del 12º arco costal izquierdo. No se observa otras lesiones traumáticas del esqueleto torácico.

Impresión:
Atelectasias bibasales, mayor a izquierda. Derrame pleural laminar bilateral. Fractura no desplazada de 12ª costilla izquierda.